Tomografía computada de tórax

Antecedentes:
Obs tromboembolismo pulmonar.

Descripción de hallazgos:
En el territorio vascular pulmonar se observan defectos de llene lobares y segmentarios bilaterales, en todos los lóbulos excepto el lóbulo medio, compatibles con tromboembolismo. El tronco de la arteria pulmonar mide 29 mm. Corazón con aumento de tamaño relativo del VD. La relación VD - VI es mayor de 1. Aorta de trayecto y calibre conservado. Vía aérea permeable. Atelectasia y condensación basal bilateral mayor en los lóbulos inferiores. Leve derrame pleural bilateral. Linfonodos mediastínicos de tamaño dentro límites normales. Adenopatías axilares izquierdas de hasta 40 mm y adenopatías cervicales inferiores izquierdas. Estructura ósea sin lesiones destructivas o infiltrativas.

Impresión diagnóstica:
Hallazgos compatibles con tromboembolismo pulmonar con signos de sobrecarga derecha. Atelectasias y focos de condensación que sugieren infarto o hemorragia. Leve derrame pleural bilateral. Adenopatías cervicales inferiores y axilares izquierdas.